TOMOGRAFÍA COMPUTADA DE TÓRAX

HALLAZGOS:
Tráquea y bronquios principales permeables. Escasas secreciones traqueales y tapones mucosos de bronquios subsegmentarios. Engrosamiento bronquial difuso. Escasas opacidades en vidrio esmerilado subpleurales y peribronquiales de la língula, del lóbulo medio y de los lóbulos inferiores, sin un claro gradiente ápico basal. No se observan nódulos pulmonares sospechosos. Superficies pleurales sin alteraciones. Corazón de tamaño normal. Derrame pericárdico laminar. Grandes vasos mediastínicos de trayecto y calibre normal. Placas ateroma calcificadas en la aorta. No se observan linfonodos mayores de 10 mm. Esqueleto tóracico sin lesiones traumáticas ni destructivas. Esteatosis hepática. Colecistolitiasis.

IMPRESIÓN:
Opacidad en vidrio esmerilado bilaterales sugieren focos inflamatorios/infecciosos, con patrón indeterminado para COVID-19. Mínimo derrame pericárdico. Leve ateromatosis aórtica.